TC de tórax

Hallazgos:
Tráquea y bronquios principales permeables. Atelectasias subsegmentarias en los segmentos basal posterior y basal lateral derechos. No se identifican imágenes de condensación ni nódulos sospechosos. Leve derrame pleural izquierdo. Corazón aumentado de tamaño. Calcificación del anillo valvular aórtico y ateromatosis calcificada de la arteria coronaria descendente anterior. Moderado derrame pericárdico, de distribución uniforme. Grandes vasos mediastínicos de trayecto y calibre conservado. Ateromatosis calcificada aórtica y de vasos supraaórticos Múltiples linfonodos menores 10 mm prevasculares y epipericárdicos. Esqueleto torácico sin lesiones traumáticas ni destructivas. Pequeño nódulo subcutáneo de 6 mm con densidad partes blandas, en la cara anterior izquierda del tórax. Esplenomegalia de hasta 15 cm. Quiste renales de aspecto simple bilaterales de hasta 30 mm. Colelitiasis. Cálculo renal izquierdo de aproximadamente 3 mm.

Impresión:
Moderado derrame pericárdico. Leve derrame pleural izquierdo. Ateromatosis calcificada aórtica y coronaria.. Esplenomegalia. Colelitiasis.